Descripción de hallazgos: Árbol tráqueo-bronquial principal permeable. Grandes vasos mediastínicos de trayecto normal. Placas calcificadas en el arco aortico. Leve dilatacion de la aorta ascendente. No se observa linfonodos mediastínicos aumentados de tamaño. Pulmones bien insuflados, sin sombras de condensación ni nódulos. Extenso derrame pleural bilateral. No se observa zonas de engrosamiento pleural . Atelectasia pasiva del parénquima pulmonar de los lobulos inferiores, adyacente al derrame pleural. Corazón de tamaño normal. Calcificaciones en arterias coronarias. Distensión del esófago,